TC de tórax
Hallazgos: Árbol traqueo-bronquial principal permeable. Focos de condensación en el lóbulo superior derecho, medio y lóbulos inferiores. Engrosamiento pleural y densidades pulmonares apicales asociado a bronquiectasias cilíndricas y leve desviación de la tráquea a derecha, de aspecto cicatricial. Leve derrame pleural bilateral. Corazón de tamaño normal. No se observa derrame pericárdico. Grandes vasos mediastínicos de trayecto y calibre normales. No se observa linfonodos mediastínicos aumentados de tamaño. Esqueleto torácico sin lesiones traumáticas ni destructivas.
Impresión diagnóstica: Neumonía multifocal. Leve derrame pleural bilateral.